HALLAZGOS:
Árbol traqueo-bronquial principal permeable. Discreta dilatación bronquiolar cilíndrica bibasal. Nódulo sólido poligonal de 8 mm en el segmento lateral del lóbulo medio (imagen 167). Finas bandas atelectásicas en lóbulos medio e inferior izquierdo. No se observan focos de condensación. Tampoco signos de enfermedad pulmonar intersticial. Superficies pleurales y pericardio sin alteraciones. Corazón de tamaño normal. Grandes vasos mediastínicos de trayecto y calibre normales. No se observan linfonodos mediastínicos aumentados de tamaño. Esqueleto torácico sin lesiones de aspecto agresivo. Múltiples lesiones focales hepáticas y renales hipodensas, posiblemente quistes. Nefrolitiasis bilateral.

IMPRESIÓN DIAGNÓSTICA:
Nódulo poligonal en el lóbulo medio, con aspecto de linfonodo intrapulmonar. Nefrolitiasis bilateral.